Informe de TC de tórax
Hallazgos: Artefacto de movimiento que degrada la calidad de la imagen. Buena opacificación de la arteria pulmonar y sus ramas. No se observa defectos de llene en el árbol arterial pulmonar sugerente de trombos. Tronco de la arteria pulmonar dilatado, mide 30 mm de diámetro. Corazón aumentado de tamaño, con relación VD/VI menor a 1. Restantes vasos del mediastino de calibre normal. Ateromatosis aórtica y coronaria calcificadas. Vía aérea principal permeable. Engrosamiento parietal bronquial difuso. Opacidades en vidrio esmerilado de distribución difusa asociadas a nódulos centrolobulillares bilaterales de predominio en lóbulos inferiores y segmentos declives, con áreas de partón de árbol en brote. No se observa focos de condensación ni nódulos sospechosos. Superficies pleurales lisas. No se observa derrame pleural. Linfonodo paratraqueal derecho de hasta 12 mm. Nódulo tiroideo izquierdo de 24 mm. Esqueleto torácico sin alteraciones. Quistes hepáticos de aspecto simple de hasta 9 cm.
Impresión: Sin evidencias de tromboembolismo pulmonar. Imágenes nodulares centrolobulillares y patrón de árbol en brote, asociado a áreas de opacidad en vidrio esmerilado. Considerar proceso inflamatorio-infeccioso en evolución. Cardiomegalia. Ateromatosis aortocoronaria calcificada. Adenopatía paratraqueal derecha. Nódulo tiroideo izquierdo. Quistes hepáticos simples.